Descripción de hallazgos:
Arbol tráqueo bronquial principal permeables. Pulmones sin imágenes de condensación ni nódulos sospechosos. Tenues opacidades en vidrio esmerilado basales derechas, inespecíficas, pudieran ser hipoventilatorias. Superficies pleurales y pericardio sin alteraciones. Corazón de tamaño normal. Calcificaciones en arterias coronarias. Grandes vasos mediastínicos de trayecto y calibre normales. No se observan linfonodos mediastínicos aumentados de tamaño. Esqueleto torácico sin lesiones destructivas. Tiroides levemente heterogénea.

Impresión diagnóstica:
Ateromatosis coronaria.